INFORME DE TC DE TÓRAX
ANTECEDENTES CLÍNICOS: Cáncer de páncreas operado 2014, control de diseminación. Se cuenta con exámenes previos, último de mayo de 2017.
DESCRIPCIÓN DE HALLAZGOS: Vía aérea principal permeable. No se observa focos de condensación. Persiste nódulo pulmonar sólido subpleural de 5 mm en el segmento superior del lóbulo inferior izquierdo (imagen 144). Opacidad pulmonar subpleural posterior del lóbulo superior derecho, que desaparece en adquisiciones en prono. Imágenes aisladas enfisema centrolobulillar. No se observa derrame pleural. Grandes vasos mediastínicos permeables y de calibre conservado. Corazón de tamaño normal. No se observa adenopatías mediastínicas. Pequeño nódulo hipodenso tiroideo derecho de 4 mm. Esqueleto torácico sin lesiones traumáticas o infiltrativas.
IMPRESIÓN: Pequeño nódulo pulmonar del lóbulo inferior izquierdo, estable.